Descripción de hallazgos: Árbol tráqueo-bronquial principal permeable. Pulmones bien insuflados, sin imágenes de condensación ni focos de contusión pulmonar. No se observa derrame pleural ni neumotórax. No se evidencia linfonodos mediastínicos aumentados de tamaño. Corazón de tamaño normal, sin derrame pericardico. Grandes vasos mediastínicos de trayecto y calibre normal. No se identifica rasgos de fractura evidentes.
Impresión: Examen sin hallazgos de significado patológico.